Informe de TC de tórax
Antecedentes clínicos: Observación tromboembolismo pulmonar.
Descripción de hallazgos: Se obtiene adecuada opacificación de la arteria pulmonar y sus ramas principales, no identificando defectos de llene compatible con trombos. Corazón aumentado de forma global, con adecuada relación de las cámaras ventriculares.. Stent en descendente anterior. Adelgazamiento parietal del VI en ápice y tercios medio y apical de la pared septal. Relación VD / VI menor de 1 Pericardio fino, sin derrame. Leve a moderado derrame pleural bilateral, con densidad líquida y sin signos de loculación. Tronco de la arteria pulmonar de calibre normal, mide 28 mm. Aorta torácica de calibre normal, con placas hipodensas algunas calcificaciones en el arco. Vía aérea central principal permeable. No identifico focos de condensación. Atenuación en vidrio esmerilado difuso con algunas opacidades más definidas perihiliares bilaterales y engrosamiento liso de los septos, mayor en lóbulos inferiores. Banda parenquimatosa apical derecha de aspecto cicatricial. Nódulos pulmonares de 5mm y 3mm en lóbulo superior derecho (imágenes 102, 117 y 120) y otro de 5 mm en lóbulo superior izquierdo (imagen 149), inespecíficos. Quiste aéreo aislado en segmento basal lateral del lóbulo inferior derecho de 14 mm, inespecífico. Linfonodos mediastínicos menores de 10 mm. Esqueleto torácico sin lesiones agresivas evidentes.
Impresión: Estudio sin evidencia tromboembolismo pulmonar. Signos de congestión pulmonar. Cardiomegalia global, con algunas áreas de adelgazamiento parietal del VI, que pueden estar en contexto de cardiopatía coronaria. Enfermedad ateromatosa aórtica y de vasos coronarios. Leve a moderado derrame pleural bilateral.